Hallazgos: Aorta torácica de calibre normal en todos sus segmentos, sin identificar flaps de disección, estenosis ni imágenes sugerentes de hematomas intramurales. Presenta leve ateromatosis mixta, algo mayor en el arco y aorta descendente. Calibre máximo de la aorta a nivel del segmento ascendente, donde mide 25 mm. Troncos vasculares supraaórticos de configuración habitual, permeables, con algunas placas ateromatosas. Normal origen de vasos coronarios. Corazón de tamaño normal. Adelgazamiento miocárdico de la pared septal y anteroseptal en sus tercios medio y apical. Pericardio fino, sin derrame. Superficies pleurales sin alteraciones. Tronco de la arteria pulmonar de calibre normal. Vía aérea central principal permeable. Tubo traqueal bien posicionado. Secreciones traqueo bronquiales bilaterales e imagen impactación mucosa bronquial bilateral. Parénquima pulmonar sin focos de condensación ni nódulos sospechosos mayores de 5 mm. Atelectasia del segmento lateral del lóbulo medio. Extenso enfisema centroacinar confluente y paraseptal de predominio en lóbulos superiores, que determina alteración de la arquitectura y disminución la vasculatura pulmonar en relación a las áreas de mayor enfisema. No identifico adenopatías mediastínicas. Esqueleto torácico sin lesiones infiltrativas evidentes. Disminución difusa de la densidad en cuerpos vertebrales.
Impresión: Estudio sin evidencia síndrome aórtico agudo. Ateromatosis aórtica y de vasos supraaórticos. Extenso enfisema pulmonar. Aparente adelgazamiento del miocárdico según lo descrito, hallazgos que pueden traducir secuelas de un infarto antiguo.